Tomografía computada de tórax
Descripción de hallazgos: Árbol traqueo-bronquial principal permeable. No se observa imágenes de condensación ni nódulos sospechosos. Superficies pleurales y pericardio sin alteraciones. Corazón de tamaño normal. Grandes vasos mediastínicos de trayecto y calibre normales. Reservorio de quimioterapia región pectoral derecha, con extremo distal del catéter en VD. No se observan linfonodos mediastínicos aumentados de tamaño. Secuela de fractura consolidada del onceavo arco costal derecho. Han aparecido múltiples pequeñas lesiones líticas en el esqueleto torácico, a modo ejemplo en primera, tercera, cuarta y séptima costillas derechas y en séptimo y octavo arcos costales izquierdos. En particular la lesión del 4ª arco costal derecho asocia a una lesión de partes blandas y la fractura del 7º arco costal anterior izquierdo se asocia a una fractura en hueso patológico y de aspecto reciente. Otra lesiones líticas de similares características se identifican en cuerpos vertebrales cervicales bajos, en cuerpos de T12 y L1 y en elementos posteriores de T4 y T6. En abdomen han aparecido múltiples lesiones hipodensas con realce periférico, sugerentes de metástasis.
Impresión: Han aparecido múltiples lesiones líticas en esqueleto torácico axial y periférico, sugerentes de metástasis. En particular una lesión el séptimo arco costal anterior izquierdo, se asocia a una fractura en hueso patológico de aspecto reciente. Han aparecido múltiples metástasis hepáticas. Extremo distal del reservorio de quimioterapia en VD.